HALLAZGOS: Árbol traqueo-bronquial principal permeable. Pulmones adecuadamente insuflados, sin imágenes de nódulos sospechosos. Persiste el extenso foco de condensación-atelectasia que compromete casi la totalidad del lóbulo inferior derecho y parte de del segmento lateral del lóbulo medio. Han aumentado los pequeños focos de condensación de los segmentos superior y basal lateral del lóbulo inferior izquierdo. No se identifica derrame pleural ni neumotórax. Corazón de tamaño normal. Ateromatosis del plano valvular aórtico y de arterias coronarias. No se observa derrame pericárdico. Grandes vasos mediastínicos de trayecto y calibre normales. Calcificaciones parietales de la aorta torácica y de vasos supraaórticos. No se observan linfonodos mediastínicos aumentados de tamaño en este estudio sin medio de contraste. Esqueleto torácico sin lesiones óseas de aspecto agresivo. Fracturas antiguas consolidadas del cuerpo esternal y del 11avo arco costal posterior izquierdo.
IMPRESIÓN: Leve progresión del compromiso pulmonar multifocal, de predominio en el lóbulo inferior derecho, con patrón atípico para COVID-19. Ateromatosis aortocoronaria. Fracturas antiguas consolidadas esternal y costal izquierda.